TOMOGRAFÍA COMPUTADA DE TÓRAX

DESCRIPCIÓN DE HALLAZGOS:
Árbol traqueo bronquial principal permeable. Grandes vasos mediastínicos de calibre y trayecto normal. Pulmones adecuadamente insuflados sin imágenes de condensación. Algunos signos de fibrosis en el segmento inferior y basales posteriores, caracterizados por patrón reticular intralobulillar y bronquioloectasias por tracción, levemente más acentuado con respecto a examen previo. No se observa panalización. Importante regresión de adenopatías supraclaviculares cervicales bajas y axilares persistiendo una adenopatía axilar de 2 cm. Adenopatía aorto pulmonar sin cambios respecto a examen previo. No se observa derrame pleural ni neumotórax. Corazón de tamaño normal. Mínimo derrame pericárdico.

IMPRESIÓN:
Importante regresión de adenopatías supraclaviculares, axilares y cervicales bajas. Enfermedad pulmonar intersticial difusa con algunos signos de fibrosis, con patrón no UIP, levemente más acentuado respecto a examen previo.